Hallazgos:
Árbol tráqueo-bronquial principal permeable. No se observan imágenes de condensación. Tenues opacidades micronodulares centrolobulillares de predominio en lóbulos superiores. No se observa derrame pleural. No se observa linfonodos mediastínicos aumentados de tamaño. Corazón de tamaño normal. Grandes vasos mediastínicos de trayecto y calibre normales. Pequeño nódulo hipodenso tiroideo derecho de 5 mm. Hernia diafragmática posterior derecha con contenido adiposo. Imágenes hepáticas focales hipodensas, la mayor de 10 mm, posiblemente quísticas.

Impresión diagnóstica:
Tenues opacidades micronodulares pulmonares bilaterales, posiblemente en relación al hábito tabáquico. Pequeño nódulo tiroideo derecho.